Tomografía computada de tórax

Hallazgos:
Arbol traqueobronquial principal permeable. Enfisema pulmonar severo centrolobulillar, predomina en lóbulos superiores. Masa de 4 cm periférica en contacto con la pleura mediastínica en el segmento superior del lóbulo inferior izquierdo. Nódulo de 2 cm en segmento lingular inferior, espiculado. Hay numerosos nódulos distribuidos al azar que miden entre 2 y 10 mm, en campo pulmonar izquierdo. Engrosamiento nodular de plano pleural izquierdo, más evidente hacia el vértice pulmonar. Adenopatías prevasculares, paratraqueales inferiores subcarinales en hilio pulmonar izquierdo, una de ellas con centro necrótico. Mínimo derrame pleural izquierdo. Corazón de tamaño normal. Aorta torácica con extensa ateromatosis del arco.

Impresión:
Los hallazgos son sugerentes de una neoplasia broncogénica del lóbulo superior izquierdo con múltiples nódulos correspondientes a implantes secundarios en el campo pulmonar izquierdo el de mayor tamaño lingular inferior y extenso compromiso nodal hiliar izquierdo y mediastínico ipsi y contralateral asociados. Engrosamiento nodular de la pleura posiblemente secundario. Ateromatosis aórtica.